Tomografía computada de tórax

Hallazgos:
Tráquea y bronquios principales permeables. Engrosamiento focal de 2 mm de grosor en pared traqueal izquierda. Pulmones adecuadamente insuflados. No se observan focos de condensación. Enfisema paraseptal de predominio en lóbulos superiores. En el segmento anterior del lóbulo superior derecho se observa un nódulo redondeado heterogéneo, con zonas de densidad en rango adiposo (hasta -20 UH) y con calcificaciónes gruesas periféricas, de bordes lisos y bien definidos, que mide 22 mm de diámetro mayor. Patrón reticular periférico sugerente de finas aelectasias subsegmentarias que desaparecen casi por completo en prono. Bulas lingulares de 26 y 16 mm de diámetro mayor. Se identifica algunas imágenes quísticas en língula y lóbulo inferior izquierdo, la mayor se ubica en segmento antero medial del lóbulo inferior izquierdo y mide 22 mm. Se observan al menos seis nódulos pulmonares subpleurales, de hasta 4 mm (imagen 133). Pleuras y pericardio impresionan sin alteraciones. Corazón de tamaño conservado. Grandes vasos mediastínicos de calibre y trayecto conservado. Linfonodos mediastínicos e hiliares de aspecto y tamaño normal. Esqueleto torácico sin lesiones traumáticas ni infiltrativas evidentes. Cuerpos vertebrales de T10 y T12 presentan imagen redondeada, trabeculada con puntos escleróticos compatibles con hemangiomas. En la corteza renal izquierda se observa dos lesiones de aspecto quístico que mide 36 y 30 mm.

Impresión diagnóstica:
Nódulo pulmonar derecho compatible con un hamartoma. Enfisema pulmonar. Pequeños nódulos pulmonares de aspecto indeterminado. Quistes renales.